HALLAZGOS:
Examen técnicamente adecuado, con buena opacificación de la arteria pulmonar y sus ramas. No se observan defectos de llene en el árbol arterial pulmonar compatibles con trombos. Tronco de la arteria pulmonar de 34 mm de diámetro. Cámaras cardiacas de tamaño aumentado, con relación VD/VI < 1. Ateromatosis parietal calcica aortica y del origen de los grandes vasos supraaorticos. Se aprecia como variante anatómica un origen bovino de la arteria carótida izquierda. Adenopatias pretraqueales, subcarinales e hiliares, de hasta 22 mm. Superficies pleurales y pericardio sin alteraciones. Árbol traqueo-bronquial principal permeable. Pulmones parcialmente insuflados, sin imágenes de condensación. Nódulo mixto de 6 mm en el segmento anteromedial del LII. Atelectasia parcial del segmento superior del LII. Bandas atelectasicas subsegmentarias bibasales. En la cabeza humeral derecha, se aprecia parcialmente un Imagen osetoblasatica y de bordes mal definidos (ya visible en radiografía del 15-06-2010). Ascenso del estómago al mediastino posterior.

IMPRESIÓN:
Examen sin evidencias de tromboembolismo pulmonar. Dilatación de la arteria pulmonar. Cardiomegalia. Adenopatia mediastinicas e hiliares, inespecíficas. Nódulo mixto en el segmento anteromedial del LII, de naturaleza indeterminada. Atelectasia parcial del segmento superior del LII. Hernia hiatal.